Informe de TC de tórax
Hallazgos: Árbol tráqueo-bronquial permeable. Enfisema pulmonar de distribución centrolobulilllar y en lóbulos superiores y áreas en vidrio esmerilado, de distribución periférica, sin cambios con respecto a examen previo. No se observan áreas de panalización. Nódulo no calcificado de 2 mm en el segmento lingular inferior, sin cambios. Nódulos calcificados de 4 y 5 mm en ambos lóbulos superiores, sin cambios. Linfonodos hiliares izquierdos paratraqueales aumentados de tamaño sin cambios importantes al comparar con estudio anterior. Aorta y arteria pulmonar de calibre conservado, con placas de ateromatosis no calcificadas a nivel del arco y aorta descendente. No se observan alteraciones pericárdicas. Corazón de tamaño normal.
Impresión diagnóstica: Control de nódulo pulmonar sin cambios con respecto a examen previo. Enfisema y compromiso pulmonar difuso sin cambios significativos. Granulomas calcificados en lóbulos superiores. Linfonodos hiliares izquierdos y paratraqueales inferiores aumentados de tamaño. Ateromatosis aortica.